Informe de TC de tórax

Hallazgos:
Vía aérea central permeable. Parénquima pulmonar de volumen y arquitectura normales, sin áreas de condensación, ni nódulos sospechosos. Pequeñas atelectasias basales izquierdas. Corazón y vasos mediastínicos de calibre y trayecto normal. No hay adenopatías mediastínicas. No se demostró derrames pleural, ni pericárdico. Reservorio en la pared torácica superior derecha con extremo de catéter en la vena cava superior. No se demostró lesión ósea destructiva.

Impresión:
Sin evidencia de diseminación torácica.